TOMOGRAFÍA COMPUTADA DE TÓRAX
HALLAZGOS: Árbol traqueo-bronquial principal permeable. Compromiso pulmonar difuso caracterizado por vidrio esmerilado y retículo intralobulillar. Se asocia a mosaico y signos de fibrosis, este último caracterizado principalmente por bronquiectasias y bronquiolectasias por tracción. La distribución es al azar en el plano axial y no presenta un claro gradiente ápico basal. No se observa foco de condensación ni derrame pleural. Corazón de tamaño normal. Leve dilatación del tronco de la arteria pulmonar. Resto de grandes vasos mediastínicos de trayecto y calibre normales. Ateromatosis cálcica aórtica . Se observa linfonodo paraaórtico de 11 mm. Resto de linfonodos mediastínicos de tamaño normal. Esqueleto torácico sin lesiones.
IMPRESIÓN: Enfermedad intersticial difusa fibrosante con patrón no UIP. Considerar neumonitis por hipersensibilidad en el diagnóstico diferencial. Ateromatosis cálcica aórtica